Tomografía computada de tórax

Descripción de hallazgos:
Tráquea y bronquios principales permeables. Grandes vasos mediastínicos de trayecto y calibre normal. Escasas placas de ateroma hipodensas en aorta descendente. Pulmones sin imágenes de condensación. No se observa nódulos mayores a 5 mm. No se observa linfonodos mediastínicos mayores de 10 mm. No se aprecia engrosamiento pleural ni derrame. Corazón de tamaño normal. Sin derrame pericárdico. Esqueleto torácico sin lesiones destructivas. Bocio difuso, sin cambios.

Impresión:
Sin evidencias de diseminación secundaria. Mínima ateromatosis aórtica. Bocio difuso.